Tomografía computada de tórax
Descripción de hallazgos: Tráquea y bronquios principales permeables. Han aparecido dos nódulos subpleurales de 6 y 4 mm en el segmento superior del lóbulo inferior derecho (imágenes 145 y 146). No se observan focos de condensación. Finas bandas atelectásicas subsegmentarias bibasales. No se observa derrame pleural. Corazón con leve dilatación del ventrículo derecho, sin cambios. Pericardio fino. Calcificaciones coronarias. Grandes vasos mediastínicos de trayecto y calibre habitual. Ateromatosis aórtica y en tronco braquiocefálico derecho. Se ha instalado un reservorio de quimioterapia en el tejido celular subcutáneo prepectoral derecho con extremo distal en la unión cavo atrial. No se observan linfonodos mediastínicos mayores a 10 mm. Discreto engrosamiento concéntrico del esófago torácico superior, sin cambios. No se identifica lesiones óseas de aspecto agresivo. Hernia diafragmática posterior derecha de contenido adiposo, sin cambios.
Impresión diagnóstica: Aparición de dos nódulos subpleurales en el lóbulo inferior derecho. Resto sin cambios significativos.